TOMOGRAFÍA COMPUTADA DE TÓRAX

DESCRIPCIÓN DE HALLAZGOS:
Arbol traqueo-bronquial principal permeable. No se identifican imágenes de condensación. No se observan nódulos mayores de 4 mm. Pleura y pericardio sin alteraciones. Corazón de tamaño conservado. Grandes vasos mediastínicos de trayecto y calibre conservados. En el tronco de la arteria pulmonar mide 26 mm y la aorta ascendente 38 mm. No se observan lesiones óseas destructivas en el presente estudio. Dilatación del esófago intratorácico con presencia de abundante líquido; en el tercio medio presenta una saliente de perfil parasagital derecha de 38 mm de morfología sacular, compatible con divertículo. No se identifican engrosamientos parietales focales asimétricos esofágicos ni cambios en la atenuación del tejido graso mediastinico. Disminución del calibre en el esófago distal en relación a la unión esofago-gástrica con escaso contenido en el estómago. Adenopatías axilares bilaterales, la mayor ubicada a derecha y mide 14 mm. Cicatrices renales izquierdas.

IMPRESIÓN DIAGNÓSTICA:
Estenosis del esófago distal y dilatación del esófago intratorácico. Divertículo esofágico en el tercio medio. Adenopatías axilares bilaterales, inespecíficas.